TC de tórax

Hallazgos:
Tráquea y bronquios principales permeables. Gran traqueocele posterior en relación a tráquea proximal. Discreta dilatación de la aorta ascendente. Escasas placas calcificadas en las paredes aórticas. Tronco de la arteria pulmonar de calibre normal. No se observa linfonodos mediastínicos aumentados de tamaño. Corazón de tamaño normal. Pericardio fino. Escasas calcificaciones en territorio de arterias coronarias. Nódulo sólido de 3 mm en el segmento anterior de lóbulo superior derecho (imagen 36). Nódulo mixto de 6 mm de diámetro en segmento anterior de lóbulo superior izquierdo (imagen 41). Adyacente a él se observa un pequeño nódulo calcificado y un bronquio subsegmentario discretamente dilatado. Pequeños nódulos pulmonares bilaterales por impactación mucosa de vía aérea periférica. Banda atelectásica paracisural en el segmento posterior de lóbulo superior derecho. No se observan signos de enfermedad pulmonar difusa. Discreta deformidad en cuña de la vértebra dorsal D12 , aparentemente por aplastamiento de su plataforma superior. Numerosos quistes hepáticos y renales, algunos de estos últimos con contenido hiperdenso.

Impresión:
Sin evidencia de enfermedad pulmonar difusa. Pequeños nódulos pulmonares, uno de ellos mixto en el segmento anterior del lóbulo superior izquierdo el que se sugiere controlar. Tráqueocele Ateromatosis aórtica. Discreta dilatación de la aorta ascendente.